INFORME DE TC DE TÓRAX
HALLAZGOS: Aorta torácica de morfología y calibre conservados. Los grandes vasos mediastínicos no muestran alteraciones evidentes. Tronco de la arteria pulmonar de 27 mm de diámetro. Cámaras cardiacas de tamaño conservado, con relación VD/VI < 1. Adyacente a la aspecto posterior de la aorta torácica descendente se identifica una masa paravertebral izquierda bien definida de 50 x 52 x 71 mm de diámetro transverso, anteroposterior, y longitudinal, respectivamente, con densidad de partes blandas, levemente heterogénea, que muestra leve realce posterior a la administración de medio contraste y no invade estructuras adyacentes.
IMPRESIÓN: No se observa derrame pleural. Pericardio sin alteraciones. No se aprecian linfonodos mediastínicos aumentado de tamaño. Vía aérea principal permeable. No se identifican imágenes de condensación ni nódulos pulmonares mayores de 6 mm. Esqueleto torácico sin lesiones traumáticas ni infiltrativas evidentes. Impresión: Masa paravertebral izquierda, según lo descrito. Considerar neoplasia de origen neurogénico como primera posibilidad diagnóstica, entre otras.